Tomografía computada de tórax
Hallazgos: Tráquea y bronquios principales permeables. No se observan focos de condensación. Nódulo pleural de 4 mm en el aspecto posterior del segmento apical del lóbulo superior derecho. Atelectasia pasiva completa del lóbulo inferior derecho y parcial del lóbulo medio y superior. Severo derrame pleural derecho, con densidad líquida, sin signos de loculación. Corazón de tamaño normal. Pericardio fino. Grandes vasos mediastínicos de trayecto y calibre normal. Defecto de llenado centrales en ramas subsegmentarias de la arteria pulmonar hacia los segmentos superior izquierdo, basal lateral izquierdo y basal anteromedial. No se observan linfonodos aumentado de tamaño. Esqueleto torácico sin lesiones destructivas.
Impresión: Severo derrame pleural derecho, sin signos de loculación, asociado a atelectasia completa del lóbulo inferior derecho y parcial del lóbulo medio y superior. Tromboembolismo pulmonar subsegmentario en ramas de la arteria pulmonar hacia los segmentos superior izquierdo, basal lateral izquierdo y basal anteromedial. Nódulo pleural derecho, de naturaleza indeterminada.